TC DE TÓRAX

HALLAZGOS:
Tráquea y bronquios permeables, de calibre normal. Leve enfisema pulmonar. Tenues opacidades en vidrio esmerilado en los lóbulos superiores, compatible con enfermedad pulmonar asociada al tabaco (bronquiolitis respiratoria). No se observan focos de condensación ni nódulos. Superficies pleurales normales. Grandes vasos de trayecto y calibre conservado. Corazón de tamaño normal. Placa de ateroma en la pared aórtica y en arterias coronarias. Corazón de tamaño normal. Pericardio sin alteraciones. Linfonodos hiliares y mediastínicos de tamaño normal. No se identifican lesiones óseas destructivas.

IMPRESIÓN:
Examen sin hallazgos sugerentes de diseminación secundaria del tórax. Leve enfisema y signos de enfermedad intersticial asociada al tabaco (bronquiolitis respiratoria). Arteriosclerosis aórtica y coronaria.